TOMOGRAFÍA COMPUTADA DE TÓRAX

HALLAZGOS:
Árbol traqueo-bronquial principal permeable. Pulmones adecuadamente insuflados, sin imágenes de condensación ni nódulos sospechosos. Superficies pleurales y pericardio sin alteraciones. Corazón de tamaño normal. Pequeñas calcificaciones en el plano valvular aórtico. Ateromatosis coronaria. Grandes vasos mediastínicos de trayecto y calibre normales. Ateromatosis del arco, segmento descendente de la aorta y vasos supraaórticos. No se observan linfonodos mediastínicos aumentados de tamaño. Esqueleto torácico sin lesiones de aspecto agresivo. En los segmentos visibles del abdomen se identifica una voluminosa masa hepática heterogénea que reemplaza y aumento de tamaño el lóbulo hepático derecho, de comportamiento hipervascular con el medio contraste. Lesión de aspecto quística renal izquierda.

IMPRESIÓN:
Examen sin evidencia de diseminación torácica de primario conocido. Ateromatosis aortocoronaria. Esclerosis calcificada leve de válvula aortica. Lesión focal hepática según lo descrito.